Descripción de hallazgos:
Árbol tráqueo-bronquial principal permeable. Grandes vasos mediastínicos de trayecto y calibre normal. Pulmones bien insuflados, sin imágenes de condensación ni nódulos. No se observa derrame pleural. No se observa linfonodos mediastínicos aumentados de tamaño. Ascenso de unión gastroesofágica con ubicación intratoráxica con sutura quirúrgica indemne. Corazón de tamaño normal.

Impresión:
Examen sin evidencia de extension toráxica de patología de base.